TOMOGRAFÍA COMPUTADA DE TÓRAX

DESCRIPCIÓN DE HALLAZGOS:
Árbol traqueobronquial principal permeable. Persiste leve engrosamiento parietal bronquial difuso. No se observan focos de condensación. Pequeños nódulos sólidos y subsólidos pulmonares derechos conocidos (imágenes 69, 81, 195, 221), sin cambios significativas. No han aparecido otros nódulos pulmonares. Enfisema paraseptal sin cambios significativos. Superficies pleurales y pericardio sin alteraciones. Corazón de tamaño normal. Stent coronario derecho. Grandes vasos mediastínicos de trayecto normal. Ateromatosis calcificada de arco y aorta descendente. No se observan linfonodos mediastínicos ni hiliares mayores a 10 mm. Esqueleto torácico sin lesiones de aspecto agresivo. Reservorio de quimioterapia pectoral derecho con extremo distal del catéter en vena cava superior. Pequeño nódulo tiroideo izquierdo, sin variaciones.

IMPRESIÓN:
Pequeños nódulos pulmonares derechos conocidos estables.